TC DE TÓRAX
ANTECEDENTES CLÍNICOS: Sepsis severa foco abdominal versus renal. Se compara con examen de octubre de 2015.
HALLAZGOS: Vía aérea principal permeable. Persiste moderado derrame pleural bilateral, sin signos de loculación, de similar cuantía que en examen previo. No se observa neumotórax. Atelectasia parcial de los lóbulos inferiores. No se observa nódulos pulmonares sospechosos. Grandes vasos del mediastino y corazón sin cambios. No se observa derrame pericárdico. Reservorio subcutáneo pectoral derecho con catéter con extremo distal en vena cava superior. Aplastamientos vertebrales múltiples también sin cambios.
IMPRESIÓN DIAGNÓSTICA: Sin variaciones significativas.